Tomografía computada de tórax
Hallazgos: Tráquea y bronquios principales permeables. No se observa alteraciones densitométricas en el parénquima pulmonar así como tampoco derrame pleural. Aorta y ramas principales de calibre conservado. No se identifica linfonodos mediastínicos mayores de 10 mm de diámetro. Corazón de tamaño límite normal alto. No se observa derrame pericárdico.
Impresión: Examen sin hallazgos de significado patológico.